Descripción de hallazgos:
Árbol traqueo-bronquial principal permeable. Leve engrosamiento bronquial asociado a algunas opacidades nodulares centrolobulillares en el segmento anterior del LSD. Atelectasia completa del LM y atelectasia subsegmentaria en segmento lingular inferior. Opacidad nodular con imágenes cistoideas en su interior de 13 mm en el segmento apical del LSD (im 44) y de 6 mm en el segmento basal lateral del LID (im 96). Nódulo subsólido en vidrio esmerilado de 5 mm en el segmento lingular inferior (im 88). No se aprecian otros nódulos mayores de 4 mm. Enfisema centrolobulillar moderado de predominio en lóbulos superiores. Superficies pleurales y pericardio sin alteraciones. Corazón de tamaño normal. Grandes vasos mediastínicos de trayecto y calibre normales. Placas parietales calcificadas aorticas y de vasos supra-aorticos. Adenopatía hiliar izquierda de aproximadamente 10 mm, ganglios para-traqueales inferiores derechos calcificados. Esqueleto torácico sin lesiones traumáticas ni infiltrativas evidentes. Nódulos tiroideos bilaterales. Imagen focal hepática hipervascular del segmento VIII de 14 mm. Voluminosa hernia de la LMSU con contenido adiposo y asas enterales, sin signos de complicación. Pequeños quistes renales izquierdos.

Impresión:
Nódulos pulmonares bilaterales, de origen indeterminado. Se sugiere controlar su evolución con tomografía computada en 3 meses. Atelectasia completa del LM y subsegmentaria lingular inferior. Focos de bronquiolitis en lóbulo superior derecho. Enfisema pulmonar moderado. Imagen focal hepática derecha, eventualmente a valorar con estudio dirigido. Ateromatosis aortica y de vasos supra-aorticos.